TC de tórax
Hallazgos: Árbol tráqueo-bronquial principal permeable. Grandes vasos mediastínicos de trayecto y calibre normal. Enfermedad pulmonar difusa caracterizada predominantemente por patrón reticular en lóbulos inferiores asociado a bronquiectasias y bronquiolectasias por tracción. En el eje axial presentan distribución periférica subpleural. Se asocia a vidrio esmerilado en estas mismas zonas. Leve enfisema centrolobulillar y paraseptal en lóbulos superiores. No se observan focos de condensación, nódulos ni zonas de atrapamiento aéreo. No se observa derrame pleural. Corazón de tamaño normal. En espacio prevascular se observa una imagen redondeada de 24 mm de contornos regulares con densidad de tejido blando que puede corresponder a una lesión dependiente del timo. Algunos linfonodos mediastínicos mayores a 10 mm, predominantes en espacio pretraqueal.
Impresión: Enfermedad pulmonar intersticial fibrosa con patrón de posible UIP. Enfisema centrolobulillar y paraseptal. Nódulo en mediastino anterior que puede corresponder a un timoma.